Informe de TC de tórax

Hallazgos:
Dilatación de la aorta ascendente, alcanzando un diámetro de 7 cm. Presenta una zona hiperdensa lineal en su lumen que puede corresponder a flap de diseccion. Abundantes placas calcificadas en las paredes aorticas. Abundantes calcificaciones en el territorio arterial coronario. Ambos bronquios fuentes se observa parcialmente colapsados (adquisición en espiración). El bronquio intermedio y bronquio lobar inferior derecho se observan con su lumen ocupado por secreciones. Condensacion y atelectasia del lobulo inferior derecho y lobulo medio. Banda atelectasica en el lobulo inferior izquierdo. Placas pleurales calcificadas,

Impresión:
requiere uso de medio de contraste ev. Condensacion y atelectasia del lobulo medio e inferior derecho. Ateromatosis calcica aortica y coronaria. Hallazgos compatibles con enfermedad pleural relacionada al asbesto.